TC de tórax
Hallazgos: Árbol traqueo-bronquial principal permeable. Múltiples focos de condensación y de opacidad en vidrio esmerilado de distribución perihiliar y periférica, algunos de ellos con morfología redondeada, que comprometen todos los lóbulos pulmonares, mayor en lóbulos inferiores. Se identifican algunas áreas con engrosamiento septal liso con apariencia de empedrado en los lóbulos superiores. No se observan nódulos pulmonares de aspecto sospechoso. Superficies pleurales y pericardio sin alteraciones. Corazón de tamaño normal. Grandes vasos mediastínicos de trayecto de calibre normal. No se observan linfonodos mediastínicos mayores de 10 mm. No se identifican lesiones óseas de aspecto agresivo.
Impresión: Neumonía multifocal con patrón sugerente de COVID 19.